Tomografía computada de tórax

Hallazgos:
Arbol traqueobronquial principal permeable. Pulmones adecuadamente insuflados, sin imágenes de condensación. Densidades lineales de aspecto cicatricial en el lóbulo superior derecho, con algunos nodulos calcificados. Densidades lineales en los lóbulos inferiores, posiblemente atelectasias subsegmentarias. Nódulo de 3 mm en el segmento superior del lóbulo inferior derecho. Nódulo de 3 mm en el segmento anterior del lóbulo superior izquierdo. No se observa derrame pleural. Corazón de tamaño normal, no se observa derrame pericárdico. Grandes vasos mediastínicos de calibre conservado, con extensas calcificaciones parietales en vasos supraaórticos, aorta torácica y arco aórtico. Tiroides aumentada de tamaño de forma difusa. Deformidad en cuña del cuerpo vertebralT12 por aplastamiento de su plataforma superior.

Impresión diagnóstica:
Sin evidencias sugerentes de desorden linfoproliferativo Nódulos pulmonares bilaterales, de naturaleza indeterminada. Ateromatosis calcica aortica. Bocio difuso.